INFORME DE TC DE TÓRAX
HALLAZGOS: Prótesis mecánica de la válvula aórtica, sin hallazgos patológicos. El diámetro a nivel de la raíz aórtica es de 32 mm. Cambios postquirúrgicos de recambio aorta ascendente con imágenes hipodensas aplanada en su aspecto antero lateral derecho, que corresponde a material trombótico organizado extraluminal entre prótesis vascular y pared aórtica nativa, y que no ha experimentado variaciones con respecto a estudios previos. Arco aórtico de calibre normal, alcanzando 29 mm segmento transverso, origen convencional de los troncos supraaórticos lo que son tortuosos, permeables. Aorta descendente torácica de calibre normal con ateroma leve. Arteria coronaria de origen convencional, sin lesiones obstructivas proximales. Arteria pulmonar de calibre normal, no hay evidencia de tromboembolismo. Pulmones bien insuflados, presentando compromiso intersticial difuso caracterizado por opacidad en vidrio esmerilado, retículo fino, sin panal ni bronquiectasias, con predominio periférico y basal, con respecto al estudio previo (tomografía computada junio 2019) no hay variaciones significativas.
IMPRESIÓN DIAGNÓSTICA: Material organizado extraluminal entre la prótesis vascular de aorta ascendente y la pared nativa, que no ha variado con respecto a estudio previo. Enfermedad pulmonar intersticial difusa morfológicamente estable al comparar con estudio previo.